Hallazgos:
Árbol traqueo-bronquial principal permeable. Discreto aumento de grosor de las paredes bronquiales, algunas imágenes de impactación mucosa bronquial. Areas de parénquima pulmonar de menor atenuación es vasos de menor calibre. Pequeños nódulos pulmoanares bilaterales inespecíficos. Opacidad nodular de 7 mm, de contornos irregulares y algo aplanado en el segmento apicoposterior del LSI (imagen 85), asociado a una banda parenquimatosa con pequeña calcificación y disminución de volumen del lóbulo superior derecho.Finas bandas atelectásicas en lóbulo superior derecho, basales derechas, en língula y lóbulo medio. Leve enfisema centrolobulillar de predominio en lóbulos superiores, mayor a izquierda. Corazón de tamaño conservado. Grandes vasos mediastínicos permeables, de calibre normal. Escasas calcificaciones de la aorta torácica. Troncos supraaórticos elongados. Arteria vertebral derecha de aspecto hipoplásico. Linfonodos mediastínicos de tamaño conservado. En pared torácica anterior derecha se observa una lesión extrapleural ovalada, parcialmente delimitada hacia su aspecto anterior y sin un claro plano de clivaje en relación a las estructuras cartilaginosas costales adyacentes. La imagen descrita mide hasta 42 mm en su eje axial mayor y presenta densidad líquida, sin identificar áreas nodulares de realce con el uso de contraste. No se observan lesiones óseas traumáticas ni destructivas evidentes en el esqueleto torácico. Glándula tiroides aumentada de tamaño, forma difusa, con nódulos hipodensos bilaterales de hasta 15 mm.

Impresión:
Imagen nodular en el lóbulo superior izquierdo, posiblemente cicatricial, aunque se sugiere controlar. Lesión extrapleural en pared torácica anterior derecha parcialmente definida, de aspecto quístico ¿tumor neural quístico? ¿Linfangioma?. Se sugiere complementar estudio con RM de pared torácica. Enfisema centrolobulillar y signos de enfermedad de la vía aérea. Ateromatosis de la aorta. Bocio multinodular.